TOMOGRAFÍA COMPUTADA DE TÓRAX
HALLAZGOS: Examen limitado por abundante artefacto de movimiento. Árbol traqueobronquial principal permeable. Múltiples focos de condensación y bandas parenquimatosas peribroncobasculares y periféricas, predominantemente en ambos lobulos inferiores, en lóbulo superior izquierdo y superior derecho, asociado a alguna opacidades en vidrio esmerilado, redondeadas, predominantemente periféricas. No se observa derrame pleural. Corazón de tamaño normal. Superficie pericárdica sin alteraciones. Grandes vasos mediastínicos de calibre conservado. Adenopatía paratraqueal inferior derecha de 10 mm. En el esqueleto torácico no se observan lesiones óseas destructivas. Cambios degenerativos dorsales.
IMPRESIÓN: Neumonía multifocal, con hallazgos altamente sospechosos de neumonía por COVID 19. Adenopatía paratraqueal inferior derecha.